Informe de TC de tórax

Descripción de hallazgos:
Destaca en este examen la presencia de una gran colección en el espacio pleural derecho, con contenido hipodenso, con engrosamiento moderado de la pleura circundante, la cual realza con el medio de contraste. Esta colección mide aproximadamente 113 x 97 x 184 mm en sus ejes transverso, anteroposterior y longitudinal respectivamente; se asocia a hipertrofia y aumento de densidad del tejido adiposo subpleural. Ejerce compresión sobre el bronquio principal derecho, desplazándolo hacia ventral y sobre el parénquima pulmonar vecino, determinando atelectasia del segmento posterior del lóbulo superior derecho y de casi la totalidad del lóbulo inferior derecho. Atelectasias sub segmentarias en lóbulo medio y língula. No se observa imágenes de condensación ni nódulos mayores a 4 mm. A izquierda no se observa derrame pleural. Corazón de tamaño normal. Leve cantidad de líquido pericárdico. Grandes vasos mediastínicos de trayecto y calibre normales. Ateromatosis aórtica. No se observan linfonodos mediastínicos aumentados de tamaño. Linfonodos hiliares derecho aumentados de tamaño, hasta 12 mm en su eje menor. Esqueleto torácico sin lesiones traumáticas ni infiltrativas evidentes.

Impresión:
Hallazgos compatibles con empiema pleural derecho. Atelectasia pasiva de los segmentos pulmonares adyacentes. Adenopatías hiliares ipsilaterales, con mayor probabilidad reactivas.